Antecedentes: Insuficiencia aórtica. Válvula bicúspide.
Descripción de hallazgos: Aorta de morfología bicúspide, con normal grosor de sus velos y sin calcificaciones significativas. Origen de ambos troncos coronarios desde el seno coronario orientado a izquierda, permeables en sus tercios proximales. Dilatación de la raíz y de aorta ascendente. El arco aórtico también muestra leve dilatación. Aorta descendente de calibre normal. No observo flaps de infección, signos de hematomas intramurales, estenosis ni ateromatosis significativa. Las medidas aproximadas son: Anillo: 28,6 x 28 mm. Región sinusal: 40 x 47 mm. Unión sino tubular: 39 x 38 mm. Aorta ascendente proximal 46 x 44 mm (diámetro máximo). Aorta ascendente distal: 40 x 40 mm. Arco proximal: 36 x 40 mm. Arco distal: 33 x 32 mm. Aorta descendente máximo: 28 x 29 mm. Aorta en unión tóraco abdominal: 26 x 26 mm. Troncos supraaórticos de origen convencional, permeables y de calibre normal. Dilatación ventricular izquierda y de grosor parietal conservado. El VI en tres cámaras presenta un diámetro diastólico de 74 mm y sistólico de 60 mm. Restantes cámaras cardíacas de tamaño normal. Valvular mitral de morfología habitual. Pericardio fino, sin derrame. No se observa derrame pleural. Tronco de la arteria pulmonar de calibre conservado, mide 28 mm. Vía aérea central principal permeable. Leve engrosamiento bronquial difuso. No se observan focos de condensación ni nódulos sospechosos. Nódulo en língula, con patrón de calcificación benigna. Linfonodos mediastínicos de tamaño normal. Esqueleto torácico sin lesiones agresivas. Cambios degenerativos en columna dorsal.
Impresión diagnóstica: Válvula aórtica bicúspide. Dilatación de la raíz aórtica, de aorta ascendente y del arco. Signos de dilatación ventricular izquierda.